Tomografía computada de tórax
Hallazgos: Arbol traqueobronquial principal permeable. Condensación multifocal que compromete mayoritariamente el lóbulo inferior derecho, con broncograma aéreo y en menor cuantía el lóbulo inferior izquierdo, hay algunos focos de condensación aislada en los segmentos lingular y medio. No se observan cavitaciones de dichas condensaciones. No observo derrame pleural ni neumotórax. Corazón de tamaño normal. Aorta de trayecto y calibre habitual. Linfonodos cervicales bajos y mediastínicos altos, aumentado en número y tamaño.
Impresión: Neumonia multifocal.